Informe de TC de tórax
Hallazgos: Árbol traqueobronquial principal permeable. No se observan focos de condensación. Nódulo bien delimitado de 12 mm en el segmento superior del LII, con cavitación central, de contorno interno liso bien definido. Pequeñas densidades centrolobulillares adyacentes. Nódulo solido de 4 mm en el lóbulo superior derecho (imagen 79). Pequeños nodulos subpleurales bilaterales con aspecto de linfonodos intrapulmonares. Impactación mucosa de bronquios subsegmentarios en ambos pulmones. No se observa derrame pleural ni neumotórax. Grandes vasos mediastínicos de trayecto y calibre normales. Corazón de tamaño normal. Mínima cantidad de líquido pericárdico laminar. No se identifican linfonodos aumentados de tamaño. Esqueleto torácico sin lesiones
Impresión: Nódulo pulmonar cavitado en el LII de reciente aparición, probablemente inflamatorio / infeccioso. Nodulo solido de naturaleza indeterminada en el lóbulo superior derecho.